Tomografía computada de tórax
Hallazgos: Vía aérea central permeable. Pulmones escasamente insuflados, atelectasias pasiva en ambos lóbulos inferiores. No se demostró nódulos sospechosos o evidencia de linfangitis. Nódulo ovalado de 4 mm en lóbulo inferior derecho (imagen 169) con características de posible linfonodo y que no ha variado. No observo alteraciones de la pleura ni el pericardio. Aorta torácica elongada y tortuosa. Ateromatosis cálcica de la aorta a nivel del arco y segmento descendente. Reservorio en pared torácica superior izquierda, catéter en vena cava superior. En la glándula tiroides se observan múltiples nódulos hipodensos.
Impresión diagnóstica: Nódulo pulmonar de aspecto benigno, que ha permanecido estable. Ateromatosis cálcica aórtica. Tiroides multinodular.